TC DE TÓRAX
HALLAZGOS: Árbol traqueo-bronquial principal permeable. Pulmones sin imágenes de condensación. Se observan al menos cinco nódulos sólidos en el pulmón derecho , el de mayor tamaño de 6 mm de diámetro en el segmento posterior del LSD (imagen 51). Granuloma calcificado en pulmón izquierdo. Cambios cicatriciales en el lóbulo inferior izquierdo. La base de la superficie diafragmática izquierda se observa engrosada y hay clips quirúrgicos en esta zona, que debe corresponder al área de resección quirúrgica. Adyacente a esta se observa un engrosamiento aspecto nodular, bien delimitado, que mide 3 x 14 mm de diámetro y que no habría el estado presente según un informe previo de Septiembre. Corazón de tamaño normal. Remanente tímico. Grandes vasos mediastínicos de trayecto y calibre normales. No se observan linfonodos mediastínicos aumentados de tamaño. Esqueleto torácico sin lesiones traumáticas ni infiltrativas evidentes. Cambios degenerativos de la columna dorsal. Pequeña hernia hiatal por deslizamiento.
IMPRESIÓN: Pequeños nódulos pulmonares de naturaleza indeterminada. Cambios quirúrgicos de resección parcial del hemidiafragma izquierdo, asociado a una formación nodular adyacente, que puede corresponder a una recidiva local de su enfermedad.